TC de tórax

Hallazgos:
Artefacto por movimiento respiratorio. Adecuado contraste de la arteria pulmonar y sus ramas principales. No se observaron defectos de llenado que sugieran trombos. Corazón aumentado de tamaño por dilatación de los ventrículos, especialmente del VI. No se observa derrame pericárdico. Aorta torácica permeable de calibre normal, con algunas placas de ateroma parietales. Hernia hiatal por deslizamiento. No se observa derrame pleural ni adenopatías. Vía aérea principal permeable. Focos de vidrio esmerilado bilaterales en todos los lóbulos, peribroncovasculares y periféricos, alguno de morfología algo redondeada en el lóbulo superior derecho, se acompañan de algunas bandas parenquimatosas e incipientes pequeños focos de condensación subpleurales bibasales. Leve enfisema pulmonar paraseptal. Sin lesiones óseas de carácter agresivo.

Impresión:
Sin evidencias de tromboembolismo pulmonar. Neumonía multifocal con patrón altamente sugerente de Covid 19. Dilatación biventricular. Ateromatosis aórtica. Hernia hiatal. Enfisema pulmonar.